DESCRIPCIÓN DE HALLAZGOS: Árbol tráqueo bronquial principal permeable. Pulmones adecuadamente insuflados, no se observa foco de condensación. Superficies pleurales y pericardio sin alteraciones. Corazón de tamaño normal. Grandes vasos mediastínicos de trayecto y calibre conservado. Calcificación en válvula aórtica de carácter leve. Ateromatosis coronaria y aórtica calcificada. Adenopatías cervicales bajas de hasta 10 mm de diámetro menor, de predominio a izquierda. Adenopatías paracardiaca de hasta 18 mm de diámetro menor, supradiafragmática derecha de hasta 10 mm de diámetro menor, retrocrural derecha de hasta 15 mm de diámetro menor y mamarias internas de hasta 9 mm. No se observan lesiones traumáticas ni destructivas evidentes. Cambios degenerativos de la columna vertebral.
IMPRESIÓN: Adenopatías cervicales bajas, paracardiaca, supradiafragmatica, retrocrural y mamarias internas. Ateromatosis aórtica y coronaria calcificada. Leve calcificación de la válvula aórtica.